Tomografía computada de tórax
Hallazgos: Tráquea y bronquios de calibre normal, permeables. Secreciones traqueales. Se ha instalado tubo de pleurostomía izquierda. Leve hidroneumotórax ipsilateral. Bolsillo anterior de líquido izquierdo con espesor de 22 mm y burbuja de gas aislada. relacionado con el área quirúrgica de la ventana pericárdica. Importantes artefactos de movimiento respiratorio. En estas condiciones se identifican algunos focos condensantes y vidrio esmerilado peribroncovascular pulmonar bilateral en ambos lóbulos superiores, mayor a derecha. Patrón micronodular no evaluable en el presente examen. Progresión del derrame pleural derecho, de moderada - severa cuantía en la actualidad. Incremento de tamaño de nódulos pleurales a derecha de hasta 35 mm en la actualidad. Importante progresión del tejido de partes blandas mediastínico, que compromete difusamente el pericardio, el septo interauricular, el tejido adiposo epipericárdico, distintas estaciones nodales en mediastino y ambos hilios pulmonares pulmonares, extendiéndose hasta el lóbulo inferior a derecha. Diminución de tamaño adenopatía paratraqueal derecha y cervicales bajas, que miden en estudio previo hasta 27 mm y miden 12 mm en la actualidad. Corazón de tamaño normal. Líquido pericárdico se confunde con proceso infiltrativo previamente descrito. Ventana pericárdica próximo a pared lateral del VI. Arteria pulmonar de menor calibre, de 23 mm en la actualidad siendo previamente de 30 mm. Aorta y troncos vasculares supraaórticos sin variación. Vena cava superior permeable, con compresión próximo a la unión cavo atrial. Catéter epicutáneo izquierdo con extremo distal en aurícula derecha. No se han agregado lesiones óseas.
Impresión diagnóstica: Extenso compromiso infiltrativo del mediastino que rodea al corazón, compromete el pericardio, el tejido adiposo que rodea el miocardio, con extensión a los hilios y el parénquima pulmonar central de rápida evolución. Leve hidroneumotórax izquierdo. Colecciones extrapleurales anteriores izquierdas relacionadas con el sitio quirúrgico de la ventana pericárdica. Focos condensantes y vidrio-esmerilado peribroncovascular bilateral, que puede corresponder a fenómenos de edema y/o inflamatorio - infecciosos Patrón micronodular no evaluable.